Hallazgos: Árbol traqueo-bronquial principal permeable. Opacidades en vidrio esmerilado bilaterales, de morfología seudonodular, con distribución periférica y peribroncovascular, alguna de ellas condensantes que comprometen todos los lóbulos pulmonares. También se identifican bandas pleuroparenquimatosas de predominio bibasales y bronquiectasias por tracción de los segmentos basales posteriores de ambos lóbulos inferiores. Superficies pleurales y pericardio sin alteraciones. Cardiomegalia. Grandes vasos mediastínicos de calibre normal. Adenopatías paratraqueales derechas de hasta 11 mm de diámetro menor, de aspecto reactivo. No se identifican otros linfonodos mediastínicos mayores a 10 mm. Esqueleto torácico sin lesiones infiltrativas ni traumáticas evidentes. Diminución de la densidad hepática en forma difusa.
Impresión: Hallazgos altamente sugerentes de neumonía por COVID-19. Cardiomegalia. Esteatosis hepática